TC de tórax
Descripción de hallazgos: Se obtiene contraste adecuado de la arteria pulmonar y sus ramas, hasta nivel segmentario. Tronco de la arteria pulmonar de calibre dentro de rangos normales. No se observa defectos de llene sugerentes de trombo. Cámaras cardiacas de tamaño normal. Árbol tráqueo-bronquial principal permeable. Grandes vasos mediastínicos de trayecto y calibre normal. Pulmones bien insuflados, sin sombras de condensación ni nódulos. No se observa derrame pleural. No se observa linfonodos mediastínicos aumentados de tamaño. Corazón de tamaño normal. Linea venosa en vena subclavia derecha.